TOMOGRAFÍA COMPUTADA DE TÓRAX

HALLAZGOS:
Control cáncer gástrico. Se cuenta con exámenes previos, último de mayo de 2019. Hallazgos. Vía aérea principal permeable. No se observa focos de condensación ni derrame pleural. Nódulo sólido poligonal en el segmento medial del lóbulo medio de 6 mm, que no ha variado significativamente desde 2016, compatible con linfonodo intrapulmonar. Opacidad nodular en vidrio esmerilado en el segmento basal medial del lóbulo inferior derecho de 7 mm, sin cambios desde 2016 (imagen 238). Grandes vasos mediastínicos permeables y de calibre conservado. Corazón de tamaño normal, no se observa derrame pericárdico. Lesión con densidad tejido adiposo en el mediastino anterior, con fina cápsula, que impronta la vena innominada y la vena cava superior, que no ha variado. No se observaron adenopatías. Leve dilatación de arterias bronquiales hasta 3,5 mm. Esófago con contenido líquido. Cambios quirúrgicos en el esófago distal. Sin lesiones óseas de carácter agresivo.

IMPRESIÓN:
Nódulo en vidrio esmerilado del lóbulo inferior derecho, sin cambios. Leve dilatación de arterias bronquiales. Lesión de estirpe lipomatosa mediastínica anterior, también sin cambios.